TOMOGRAFÍA COMPUTADA DE TÓRAX

DESCRIPCIÓN DE HALLAZGOS:
Árbol traqueo bronquial principal permeable. No se observa imágenes de condensación. Los nódulos pulmonares del segmento superior del lóbulo inferior derecho (Imagen 119), del segmento basal anteromedial del lóbulo inferior izquierdo (imagen 168) y el nódulo sólido poligonal paracisural derecho (imagen 114), persisten estables. No han aparecido nuevos nódulos pulmonares. Superficie pleural y pericardio sin alteraciones. Corazón de tamaño normal. Grandes vasos mediastínicos de calibre y trayecto conservado. No se observa adenopatías mediastínicas. Esqueleto torácico sin lesiones traumáticas ni destructivas evidentes.

IMPRESIÓN DIAGNÓSTICA:
Control de sarcoma operado. Nódulos pulmonares indeterminados, sin cambios.